HALLAZGOS: Vía aérea principal permeable. No se observa focos de condensación ni nuevos nódulos pulmonares. Un pequeño nódulo a 4 mm del segmento basal lateral del lóbulo inferior izquierdo no ha variado desde 2008. No se observa derrame pleural. Grandes vasos mediastínicos permeables y de calibre normal. Corazón de tamaño normal, no se observa derrame pericárdico. Hernias diafragmáticas posteriores con contenido adiposo. Linfonodos mediastínicos normales. Sin lesiones óseas de carácter agresivo.
IMPRESIÓN DIAGNÓSTICA: Sin evidencias de diseminación secundaria.